HALLAZGOS:
Se obtiene contraste adecuado de la arteria pulmonar y sus ramas. Fino defecto lineal en la arteria interlobar derecha y otro a nivel de la bifurcación de los segmentos basales, sugerente de residuo de trombo antiguo. No provocan occlusion de la rama arterial. Camaras cardiacas de tamaño normal. Relación VD/VI menor a 1. Tronco de la arteria pulmonar de calibre normal Árbol tráqueo-bronquial principal permeable. Grandes vasos mediastínicos de trayecto y calibre normal. Pulmones bien insuflados, sin sombras de condensación ni nódulos. No se observa derrame pleural. No se observa linfonodos mediastínicos aumentados de tamaño.

IMPRESIÓN DIAGNÓSTICA:
Defectos lineales en arteria interlobar derecha, compatibles con residuos de trombos, No se observa signos de sobrecarga del VD.